TC de tórax
Hallazgos: Árbol traqueo-bronquial principal permeable. Patrón reticular subpleural bilateral, asociado a bronquiectasias por tracción en todos los lóbulos, sin áreas categóricas de panal. Areas de condensación parchadas periféricas, mayores a derecha. No se observa derrame pleural ni pericárdico. Corazón de tamaño normal. Dilatación del tronco de la arteria pulmonar, mide 35 mm. El resto de los grandes vasos mediastínicos mantienen trayecto y calibre conservados. Mínima ateromatosis aórtica calcificada. Se observan algunas adenopatías mediastínicas aumentadas de tamaño, hasta 13 mm en el grupo paratraqueal inferior derecho y subcarinales. Esqueleto torácico sin lesiones traumáticas ni infiltrativas evidentes.
Impresión diagnóstica: Enfermedad pulmonar difusa fibrosante, con algunos signos que sugieren sobreinfección - exacerbación. Dilatación del tronco arteria pulmonar, posiblemente en contexto de hipertensión pulmonar. Mínima ateromatosis aórtica. Adenopatías mediastínicas.